Tomografía computada de tórax

Descripción de hallazgos:
Examen técnicamente adecuado, con buena opacificación de la arteria pulmonar y sus ramas. No se observan defectos de llene en el árbol arterial pulmonar compatibles con trombos. Tronco de la arteria pulmonar de 25 mm de diámetro. Cámaras cardiacas de tamaño conservado, con relación VD/VI < 1. Grandes vasos mediastínicos sin alteraciones. Linfonodos paratraqueales superiores izquierdos, prominentes, miden hasta 12 mm de diámetro mayor. Superficies pleurales y pericardio sin alteraciones. Árbol traqueo-bronquial principal permeable. Sobre los focos de condensación con áreas en árbol en brote vistos en el examen previo, se agregan opacidades parchadas, en vidrio esmerilado, que presentan una distribución similar al alteraciones antes descritas, con predominio en hemitórax izquierdo. Además se observa una cavitación apical izquierda, que actualmente mide hasta 6 mm, de tamaño incipiente en estudio previo. Persisten extensas áreas de menor densidad e hipovasculares, especialmente en la língula y lóbulo inferior izquierdo. Adenopatías axilares bilaterales, sin cambios respecto a estudio previo. Bazo aumentado de tamaño mide hasta 13,6 cm de diámetro mayor.

Impresión diagnóstica:
Examen sin evidencias de tromboembolismo pulmonar. Opacidades parcheadas sobreagregadas a focos de condensación vistos en examen previo, que puede corresponder a progresión de neumonia, sin embargo, dado el contexto clinico de hemoptisis , otra posibilidad es que corresponda a hemorragia alveolar. Pequeña lesión quística apical izquierda, de mayor tamaño que en examen previo. Signos de bronquiolitis obliterativa. Adenopatías axilares bilaterales. Esplenomegalia.